Hallazgos:
Tráquea y bronquios principales permeables. Opacidad de contornos bien delimitados de aproximadamente 30 mm en el segmento lingular superior, asociado a clips , de aspecto post quirúrgico. Persiste opacidad en vidrio esmerilado en el segmento posterior del lóbulo superior derecho de 8 mm, similar a examen previo. Imágenes nodulares de hasta 4 mm en ambos campos pulmonares, ya presentes en estudio previo y sin variaciones significativas. Superficies pleurales de características conservadas. No se observa derrame pleural. Grandes vasos mediastínicos de calibre y trayecto normales. No se identifica linfonodos mediastínicos aumentados de tamaño. Corazón de tamaño normal.

Impresión:
Opacidad lingular de aspecto post quirúrgico. Nódulos pulmonares bilaterales de naturaleza indeterminada, sin cambios respecto a examen previo.